Informe de TC de tórax

Hallazgos:
Árbol tráqueo bronquial principal permeable. Se observan bronquiectasias con disminución de volumen del parénquima a nivel del lóbulo medio. Opacidades centrolobulillares en ambos pulmones y opacidades en vidrio esmerilado en las bases. No se observan focos de condensación. Adenopatias mediastinicas prevasculares, el mayor de 12 mm de diámetro. Corazón de tamaño conservado. Se observan stent en descendente anterior circunfleja y coronaria derecha. Grandes vasos mediastínicos de calibre conservado. Adenopatías axilares bilaterales.

Impresión:
Bronquiectasia y disminución de volumen de lóbulo medio. Densidades centrolobulillares y areas de atenuacion en vidrio esmerilado en ambos pulmones, posiblemente relacionadas al tabaco. Adenopatías mediastínicas prevasculares y axilares.